Hallazgos:
Árbol tráqueo-bronquial principal permeable. Grandes vasos mediastínicos de trayecto y calibre normal. Abundantes placas ateromatosas calcificadas en sus paredes Foco de condensación en el segmento basal posterior del lobulo inferior izquierdo. Pequeño derrame pleural izquierdo. No se observa linfonodos mediastínicos aumentados de tamaño. Corazón de tamaño normal.

Impresión:
Foco de condensación del lobulo inferior izquierda. Los principales diagnósticos diferenciales a considerar incluyen neumonia , lesión neoplásica e infarto.